Tomografía computada de tórax
Hallazgos: Traquea y bronquios principales de configuración normal. No se identifican masas pulmonares. Existen tres nódulos calcificados el mayor de ellos de 2 mm en los segmentos basales del lóbulo inferior derecho. Existe otros 2 pequeños nódulos parcialmente calcificados en el segmento apicoposterior del lóbulo superior izquierdo de hasta 2 mm. No hay evidencias de derrame pleural ni neumotórax. Aorta torácica, arteria pulmonar y troncos arteriales supraaórticos permeables y de calibre normal. No se identifican adenopatías hiliares ni mediastínicas. Corazón de tamaño normal sin evidencias de derrame pericárdico.
Impresión: Examen sin evidencias de diseminación pulmonar de patología de base.